TC de tórax

Descripción de hallazgos:
Árbol tráqueo-bronquial principal permeable. Bronquiectasias centrales en el segmento basal anterior y lateral del lobulo inferior derecho, que se interrumpen abruptamente en relación a bandas densas de aspecto cicatricial que contactan la superficie pleural. Grandes vasos mediastínicos de trayecto y calibre normal. Pulmones bien insuflados, sin sombras de condensación ni nódulos. No se observa derrame pleural. Adherencia pleurofrenica en el seno costofrenico lateral derecho. No se observa linfonodos mediastínicos aumentados de tamaño. Corazón de tamaño normal.

Impresión:
Cambios posquirúrgicos del segmento basal lateral derecho (probablemente resección en cuña en los segmentos basal lateral y anterior del lobulo inferior derecho). Bronquiectasias en los segmentos referidos. .